Hallazgos: Vía aérea principal permeable. Engrosamiento difuso las paredes bronquiales, secreciones en los bronquios fuente. No se observa focos de condensación ni nódulos sospechosos. Densidades micronodulares centrolobulillares en vidrio esmerilado periféricas en los lóbulos superiores. Atelectasia de los segmentos medial del lóbulo medio y lingular inferior. No se observa derrame pleural. Corazón de tamaño normal. No se observa derrame pleural. Grandes vasos mediastínicos de trayecto y calibre normal. Calcificaciones parietales de la aorta. No se observan linfonodos aumentados de tamaño. Esqueleto torácico sin lesiones traumáticas ni destructivas.
Impresión: Signos de bronquiolitis respiratoria, posiblemente en relación con hábito tabáquico. Atelectasias en lóbulo medio y língula. Ateromatosis aórtica.